Tomografía computada de tórax

Hallazgos:
Adecuado contraste de la arteria pulmonar y sus ramas. No se observa defectos de llene sugerentes de trombos. Tronco arterial pulmonar de calibre normal. Corazón de tamaño normal, no se observa derrame pericárdico. Aorta torácica de calibre normal. No se observa adenopatías. Superficie pleural lisa, sin derrame. Vía aérea principal permeable. No se observa condensaciones ni nódulos pulmonares. Esqueleto torácico sin lesiones destructivas o traumáticas. Clips metálicos en el lecho vesicular.

Impresión:
Sin evidencias de tromboembolismo pulmonar.